TOMOGRAFÍA COMPUTADA DE TÓRAX
ANTECEDENTES CLÍNICOS: Paciente con covid 19 (+) en día 12. Estudio neumonía por covid19
HALLAZGOS: Vía aérea central principal permeable. Imágenes de condensación y opacidades en vidrio esmerilado de claro predominio periférico y hacia las bases pulmonares, con menor compromiso de zonas medias y en lóbulos superiores. Escasos focos peribronquiales. Superficies pleurales y pericardio sin alteraciones. Corazón de tamaño normal. Grandes vasos mediastínicos de calibre y trayecto conservados. Linfonodos mediastínicos menores de 10 mm. Linfonodos peri esofágicos de hasta 8 mm. Esqueleto torácico sin lesiones agresivas evidentes. Nódulo hipodenso de 11 mm en el istmo tiroideo. Hígado con algunas lesiones focales de densidad líquida, que pueden corresponder a quistes.
IMPRESIÓN: Hallazgos altamente sugerentes de neumonía covid 19. Nódulo tiroideo.